TC DE TÓRAX
HALLAZGOS: Vía aérea principal permeable. No se observa imágenes de condensación. Nódulo de 4 mm en el segmento lateral del lóbulo medio. No se observa derrame pleural ni neumotórax. Grandes vasos mediastínicos de calibre conservado, con algunas placas de ateroma calcificadas parietales aórticas y elongación de los troncos supraaórticos. Corazón de tamaño conservado. Linfonodos mediastínicos de tamaño normal.
IMPRESIÓN: Pequeño nódulo pulmonar del lóbulo medio de naturaleza indeterminada. Ateromatosis cálcica aórtica.